Antecedentes:
Observación TEP.

Hallazgos:
Se explora en el territorio de la arteria pulmonar. No se identifican defectos endoluminales sugerentes de tromboembolia. Arteria pulmonar de calibre normal, con adecuada relación aorto - pulmonar. Mide 23 mm. Tráquea y bronquios de calibre normal, permeables. Masa pulmonar periférica de 49 mm cavitada, de paredes engrosadas, con nivel hidroaéreo en su interior, marginada por halo en vidrio esmerilado. Se ubica en segmento basal lateral del lóbulo inferior izquierdo. La lesión contacta la pleura, determinando engrosamiento pleural focal, con espesor de 3 mm. Múltiples nódulos centrolobulillares y árbol en brote en lóbulo superior izquierdo, mayor en língula , así como en ambos lóbulos inferiores mayor izquierda. No se identifican otras áreas de condensación. No hay evidencias de derrame pleural. Aorta de calibre y trayecto normales. Tronco vasculares supraaórticos permeables. Origen de vertebral izquierda de cayado aórtico. No se identifican adenopatías mediastino. Adenopatía hiliar izquierda de 15 mm. No se observan lesiones óseas destructivas.

Impresión:
Examen sin evidencias de tromboembolia pulmonar. Masa pulmonar cavitada compatible con absceso pulmonar o TBC. Si bien parece menos probable, debe considerarse en el diagnóstico diferencial lesión neoplásica por lo que se sugiere control.